Tomografía computada de tórax
Antecedentes clínicos de daño hepático crónico con hepatocarcinoma. Compromiso de conciencia y bradicardia extrema. Se dispone tomografía computada previa del 2 de abril del 2019. Hallazgos. Hipoinsuflación pulmonar. Tráquea y bronquios de calibre normal, permeables. Se ha instalado tubo endotraqueal en buena ubicación. Secreciones traqueobronquiales. Bandas atelectásicas subsegmentarias en segmentos basal posterior de ambos lóbulo inferiores y en língula. No se identifican áreas de condensación ni nódulo en vidrio esmerilado del lóbulo inferior izquierdo. Leve derrame pleural bilateral. Corazón con dilatación de cavidades derechas, con ventrículo de 42 mm de diámetro y aurícula derecha de 29 cm2. Leve ateromatosis cálcica en arterias coronarias en territorio coronario izquierdo, DA y CD. Se ha instalado sonda de marcapaso yugular derecho con extremo distal en ápex del VD. Se observa que el electrodo sobrepasa al miocardio contenido por pericardio, sin evidencia derrame pericárdico ni edema. Se ha instalado además catéter venoso yugular izquierdo con extremo distal en vena cava superior. Arteria pulmonar de 22 mm. Extenso defecto de llene tromboembólico, que compromete la bifurcación de la arteria lobar y arterias segmentarias para lóbulo inferior izquierdo. Compromete además arterias subsegmentarias basal posterior y basal lateral ipsilateral. No se identifican otros defectos tromboembólico. Aorta de calibre normal, con pequeña placa de ateroma parcialmente calcificada las paredes. Leve ateromatosis parcialmente calcificada la arteria subclavia izquierda no obstructiva. No se identifican adenopatías en mediastino. Pequeñas hernia hiatal y varices periesofágicas, sin cambios. No se han agregado lesiones óseas destructivas.
Impresión diagnóstica: Tromboembolismo pulmonar que compromete arterias lobar, segmentarias y subsegmentarias para lóbulo inferior izquierdo. No se observan signos de sobrecarga ventricular derecha. Cardiomegalia a expensas de dilatación de cavidades derechas Se ha instalado sonda de marcapaso ventricular derecho apical, con electrodo que sobrepasa la pared ventricular. Ateromatosis aortocoronaria y de arteria subclavia izquierda, sin cambios. Leve derrame pleural bilateral. Atelectasias subsegmentaria en ambos lóbulo inferiores y língula. Pequeñas varices periesofágicas.